Tomografía computada de tórax
Descripción de hallazgos: Tubo de drenaje pleural izquierdo con su extremo distal en el tercio medio región posterior hemitórax ipsilateral. . Tubo de drenaje pleural derecho con su extremo distal en el tercio superior. Ascenso gástrico. Drenaje mediastínico en el espacio prevascular. Ha aumentado el neumomediastino. La colección retrotraqueal superior izquierda de características aéreas ha aumentado de tamaño, alcanzando los 61 x 10 mm, en la zona de anastomosis esófago-gástrica, a nivel del arco aortico, se identifica dehiscencia de 18 mm. Árbol traqueo-bronquial de distribución habitual, permeable. Densidades reticulares de predominio en las bases, con configuración en panal de abejas, asociado a la presencia de enfisema de predominio en los ápices. Leve derrame pleural bilateral, que ha disminuido respecto a examen previo. Leve neumotórax izquierdo sin cambios significativos Foco de condensación y atelectasia del LID. Cámaras cardiacas de tamaño dentro de rangos normales. Sonda en el estomago ascendido, avanzada hasta abdomen. Línea venosa subclavia derecha con su extremo distal en vena cava superior. Mayor enfisema subcutáneo bilateral. Sonda enteral con extremo distal en abdomen. Linfonodo calcificado en hilio derecho.
Impresión diagnóstica: Ha aumentado la colección retrotraqueal superior izquireda, observandose deshiscencia de la anastomosis esofago-gastrica.. Derrame pleural bilateral leve. Leve neumotórax izquierdo.